Hallazgos:
Examen técnicamente adecuado, con buena opacificación de la arteria pulmonar y sus ramas. Defecto de llene endoluminal de la arteria para el segmento basal posterior del lóbulo inferior derecho, de ubicación central y que dilata levemente el vaso comprometido. No se observan otros defectos de llene en el árbol arterial pulmonar compatibles con trombos. Tronco de la arteria pulmonar de 25 mm de diámetro. Cámaras cardiacas de tamaño conservado, con relación VD/VI < 1. Grandes vasos mediastínicos sin alteraciones. No se observan linfonodos mediastínicos aumentados de tamaño. Superficies pleurales y pericardio sin alteraciones. Árbol traqueo-bronquial principal permeable. Pulmones adecuadamente insuflados, sin imágenes de condensación. Nódulo en vidrio esmerilado redondeado de hasta 7 mm en el segmento lateral del lóbulo medio. Esqueleto torácico sin lesiones traumáticas ni infiltrativas evidentes.

Impresión diagnóstica:
Signos de tromboembolismo pulmonar segmentario sin sobrecarga del ventrículo derecho. Nódulo en vidrio esmerilado de 7 mm en el segmento lateral del LM.